Informe de TC de tórax

Hallazgos:
Numerosos nódulos pulmonares sólidos bilaterales de distribución aleatoria y diversos tamaños, algunos formando conglomerados que alcanzan los 45 mm de diámetro. Mínimo derrame pleural bilateral. Numerosas adenopatías mediastinicas comprometiendo prácticamente todos los grupos ganglionares. La mayor paratraqueal inferior derecha de 34 mm de diámetro. Disminución de calibre de traquea proximal por compresión de la glandula tiroidea y adenopatías mediastinicas. Adenopatía axilar izquierda de 17 mm. Corazón de tamaño normal. Arteria subclavia derecha aberrante, con trayecto retroesofágico. Restantes grandes vasos mediastínicos de trayecto y calibre normales. Esqueleto torácico sin lesiones de aspecto agresivo. Tiroides aumentada de tamaño, con su parénquima reemplazado por lesiones nodulares heterogéneas. Hernia hiatal por deslizamiento.

Impresión diagnóstica:
Adenopatias mediastínicas y nódulos pulmonares bilaterales compatibles con metástasis . Mínimo derrame pleural bilateral. Bocio difuso, con lesiones nodulares bilaterales.